TOMOGRAFÍA COMPUTADA DE TÓRAX

DESCRIPCIÓN DE HALLAZGOS:
Examen técnicamente adecuado, con buena opacificación de la arteria pulmonar y sus ramas. No se observan defectos de llene endovasculares en el árbol arterial pulmonar compatibles con trombos. Tronco de la arteria pulmonar de 22 mm de diámetro. Relación VD/VI < 1. Ambos valores en rango normal. Grandes vasos mediastínicos sin alteraciones. Linfonodos mediastínicos de tamaño normal. Corazón aumentado de tamaño. Leve derrame pericárdico y pleural bilateral. Árbol traqueo-bronquial principal permeable. En el parénquima pulmonar se observan áreas de condensacion pulmonar mal definidas múltiples difusas en vidrio esmerilado con predominio en ambos lóbulos superiores y lóbulos inferiores. Áreas de consolidación atelectasica en segmentos basales inferiores mayor a derecha. No se observa panalización. Atelectasias en lóbulos inferiores bilaterales Esqueleto torácico sin lesiones. Hígado disminuido de tamaño con contorno nodular. Ascitis moderada. Várices esofágicas.

IMPRESIÓN:
Examen sin evidencias de tromboembolismo pulmonar.Atelectasias basales bilaterales. Imágenes de condensación pulmonar en vidrio esmerilado que hacen planteable descartar su probable origen infeccioso Leve derrame pericárdico y pleural bilateral.